Hallazgos:
Vía aérea principal permeable. No se identifica imágenes de condensación ni nódulos sospechosos. No se reconoce derrame pleural. Corazón de tamaño normal. Ateromatosis calcificada de vasos coronarios. Leve cantidad de líquido pericárdico. Grandes vasos mediastínicos de calibre y trayecto conservados. Ateromatosis calcificada en el arco aórtico. No se identifica adenopatías mediastínicas. Esqueleto sin lesiones traumáticas infiltrativas. Nódulos tiroideos calcificado bilaterales de hasta 8 mm.

Impresión:
Ateromatosis calcificada aórtica y de vasos coronarios.